Tomografía computada de tórax

Hallazgos:
Árbol traqueo-bronquial principal permeable. Opacidad irregular parcialmente calcificada en el segmento anterior del LSD, de aspecto residual 3 Nódulos de 3 mm en el LID, ubicados en los segmentos superior paracisural (IM74), anterior (IM 86) y lateral (IM 105) Leve engrosamiento pleural bibasal Pericardio sin alteraciones. Corazón de tamaño normal. Grandes vasos mediastínicos de trayecto y calibre normales. El tronco de la arteria pulmonar mide 30 mm. En ubicación paracardiaca derecha hay dos linfonodos de 9 y 6 mm (img 114 y 83), de aspecto sospechoso. Esqueleto torácico sin lesiones destructivas

Impresión diagnóstica:
Adenopatias paracardiacas derechas de aspecto sospechoso. Pequeños nódulos pulmonares de aspecto inespecífico.